Informe de TC de tórax
Descripción de hallazgos: Tráquea y bronquios principales de calibre conservado, permeables. Disminución de volumen de ambos lóbulos inferiores con bandas atelectasicas subsegmentarias.. Derrame pleural laminar bilateral. Nódulo de 11 mm en el segmento basal anterior del LID. Nódulo periférico de 5 mm en este mismo segmento. Nódulo de 5 mm en la periferia del segmento basal anteromedial izquierdo. Grandes vasos de trayecto y calibre conservado. El tronco de la arteria pulmonar mide 24 mm, la aorta ascendente 27 mm y la aorta descendente 24 mm. Corazón de tamaño normal. Pericardio sin alteraciones. No se observa linfonodos mediastínicos, hiliares y parietales mayores a 10 mm.
Impresión: Atelectasia parcial de los lóbulos inferiores. Derrame pleural laminar bilateral. Nódulos pulmonares de naturaleza indeterminada. El mayor de ellos es sospechoso de una metástasis.